TC de tórax

Descripción de hallazgos:
Sonda enteral avanzada hacia estomago. Vía venosa central con su extremo distal en vena cava superior. Tráquea y bronquios principales permeables. Pulmones regularmente insuflados, sin nódulos. Persiste atelectasia - condensación de ambas bases pulmonares, asociado a derrame pleural bilateral moderado mayor a izquierda. No se observa linfonodos mediastínicos aumentados de tamaño. Grandes vasos mediastínicos de calibre normal. Corazón levemente aumentado de tamaño.

Impresión:
Atelectasia - condensación de ambas bases pulmonares. Derrame pleural bilateral moderado mayor a izquierda.